Hallazgos: Árbol traqueo-bronquial principal permeable. Nódulo de 5 mm en el lóbulo medio (Imagen 186). No se observa focos de condensación. Engrosamiento pleural apical bilateral. No se observa derrame pleural. Corazón de tamaño normal. Pericardio sin alteraciones. Grandes vasos mediastínicos de trayecto y calibre normales. Leve dilatación de arteria bronquial derecha, mide 3 mm. No se observa linfonodos mediastínicos aumentados de tamaño. Esqueleto torácico con cambios degenerativos multisegmentarios, sin evidencia de lesiones traumáticas ni destructivas.
Impresión: Pequeño nódulo pulmonar derecho, de carácter indeterminado.